TC de tórax
Descripción de hallazgos: Árbol traqueo-bronquial principal permeable. Secreciones en el lumen de la tráquea. Engrosamiento parietal difuso de la vía aérea. Pulmones hiperinsuflados, sin imágenes de condensación ni nódulos sospechosos. Extenso enfisema centrolobulillar y paraseptal, de predominio en lóbulos superiores, asociado a algunas bulas en los ápices de hasta 6 cm. Tenues opacidades en vidrio esmerilado en el segmento anterior del lóbulo superior derecho y lóbulo medio. Atelectasias subsegmentarias bibasales y en língula. No se observa derrame pleural. Pericardio sin alteraciones. Corazón de tamaño normal. Leve aumento de calibre de las ramas principales de la arteria pulmonar, el tronco mide 29 mm. Aorta de calibre normal, con placas de ateroma calcificadas, así como en ramas supraaóticas y arterias coronarias. Algunos linfonodos mediastínicos menores de 10 mm. Esqueleto torácico sin lesiones destructivas. Imagen nodular suprarrenal izquierda de 25 mm y -4UH. Imágenes hipodensas renales bilaterales de hasta 13 mm a derecha, que pudieran corresponder a quistes. Calcificación de 4 mm en el cuerpo del páncreas.
Impresión diagnóstica: Severo enfisema pulmonar. Nódulo suprarrenal izquierdo con caracteres de adenoma. Ateromatosis cálcica aórtica, de troncos supraaórticos y coronaria.